Tomografía computada de tórax
Descripción de hallazgos: Artritis reumatoide, bronquiolitis, bronquiectasias. No se cuenta con exámenes previos. Hallazgos. Vía aérea central permeable. Bronquiectasias cilíndricas en lóbulos inferiores. Impactaciones mucosas de la vía aérea distal. No se observa focos de condensación. Pequeño nódulo calcificado en lóbulo superior izquierdo, benigno. Tres nódulos sólidos periféricos en el segmento basal anteromedial del lóbulo inferior derecho, el mayor de 7 mm y otros nódulos en el segmento basal anteromedial del lóbulo inferior izquierdo de 4 mm. Atelectasia en banda crónica basal anteromedial del lóbulo inferior izquierdo. Leve enfisema pulmonar paraseptal. Disminución de calibre de las estructuras vasculares del pulmón, especialmente en los lóbulos inferiores. Engrosamiento septal y retículo subpleural bibasal, mayor a derecha, con algunas bronquiolectasias por tracción, sin panal. No se observa derrame pleural. Grandes vasos mediastínicos de calibre normal. Calcificaciones parietales en la aorta. Corazón de tamaño conservado, no se observa derrame pericárdico. Calcificaciones coronarias. Hernia hiatal, con fondo gástrico ascendido al tórax. No se observa adenopatías. Linfonodos mediastínicos e hiliares calcificados. Sin lesiones óseas de carácter destructivo. Pequeño nódulo hipodenso en el lóbulo tiroideo izquierdo.
Impresión diagnóstica: Bronquiectasias y signos de enfermedad de la vía aérea. Enfermedad pulmonar intersticial, con algunos elementos de fibrosis, con patrón indeterminado. Pequeños nódulos pulmonares bilaterales de naturaleza indeterminada. Leve enfisema pulmonar. Ateromatosis aortocoronaria. Hernia hiatal.